TC de tórax

Descripción de hallazgos:
Tráquea y bronquios principales permeables. Pulmones adecuadamente insuflados, de volumen y arquitectura normal. No observo nódulos mayores de 4 mm. No hay signos de compromiso intersticial pulmonar. Superficies pleurales normales, sin derrame pleural. Corazón y vasos mediastino de características normales. No se demostró adenopatías mediastínicas.

Impresión:
Sin hallazgos de significado patológico.